TC de tórax

Hallazgos:
Vía aérea principal permeable. No se observa imágenes de condensación. Fenómenos hipoventilatorios pulmonares bibasales. Derrame pleural laminar basal derecho. No se observa derrame pleural izquierdo. Grandes vasos mediastínicos de trayecto y calibre normales. Corazón de tamaño normal. No se observan linfonodos mediastínicos mayores de 10 mm. Cambios post quirúrgicos en esófago distal. Reservorio de quimioterapia en la pared torácica anterior izquierda con catéter con extremo en vena cava superior, actualmente sin imágenes sugerentes de trombos en su trayecto.

Impresión diagnóstica:
Derrame pleural laminar derecho.